INFORME DE TC DE TÓRAX
HALLAZGOS: Pulmones adecuadamente insuflados. Árbol tráqueo - bronquios principal permeable. No se observa focos de condensación pulmonar ni nódulos. Se observa una adenopatía pre vascular de 1.4 cm de diámetro menor, sin variaciones significativa. No se observan otras linfonodos mediastínicos aumentados de tamaño. Estructuras vasculares mediastínicas principales de configuración habitual, permeables. Placas de ateromas cálcicas, aórticas y coronarias. Corazón de tamaño normal, sin signos de derrame pericárdico. Destaca la presencia de burbujas de gas en mediastino anterior.
IMPRESIÓN DIAGNÓSTICA: Control de linfoma. Adenopatía pre vascular sin cambios significativos respecto a examen previo. Minimo neumomediastino.